TC de tórax
Hallazgos: Árbol tráqueo-bronquial principal permeable. Grandes vasos mediastínicos de trayecto y calibre normal. Corazón de tamaño normal. No se observa linfonodos mediastínicos aumentados de tamaño. Pulmones bien insuflados, sin sombras de condensación. Imágenes aisladas de enfisema centrolobulillar. Pequeños nódulos pulmonares bilaterales, el mayor de ellos en el segmento basal anteromedial izquierdo de 5 mm, todos sin cambios significativos al comparar con examen previo. No se observa aparición de nuevos nódulos. No se observa derrame pleural ni pericardico.
Impresión: Pequeños nódulos pulmonares de naturaleza indeterminada, sin cambios al comparar con examen previo.